TC de tórax
Hallazgos: Árbol traqueo-bronquial principal permeable. Pulmones adecuadamente insuflados, sin imágenes de condensación ni nódulos sospechosos mayores de 5 mm. Escaso enfisema paraseptal y centracinar del lóbulo superior derecho. Fenómenos hipoventilorios en áreas de declive. No hay derrame pleural ni pericardico. Corazón de tamaño normal. Escasa ateromatosis coronaria. Grandes vasos mediastínicos de trayecto y calibre normales. No se observan linfonodos mediastínicos aumentados de tamaño. Esqueleto torácico sin lesiones de aspesto agresivo. Litiasis renal izquierda puntiforme.
Impresión diagnóstica: Examen sin evidencia de diseminación torácica. Enfisema pulmonar. Ateromatosis coronaria.